TC de tórax
Hallazgos: Examen técnicamente adecuado, con buena opacificación de la arteria pulmonar y sus ramas. Defecto de llene intraluminal en las ramas arteriales pulmonares de los segmentos basales posterior, lateral, anterior y medial del lóbulo inferior derecho compatibles con trombos. Se observa otro pequeño defecto de llene en una rama arterial pulmonar subsegmentaria basal medial del lóbulo inferior izquierdo. Tronco de la arteria pulmonar de 24mm de diámetro. Cámaras cardiacas de tamaño conservado, con relación VD/VI < 1. Grandes vasos mediastínicos sin alteraciones. No se observan linfonodos mediastínicos aumentados de tamaño. Superficies pleurales y pericardio sin alteraciones. Árbol traqueo-bronquial principal permeable. Opacidad periférica mal definida, con una zona en forma de cuña, ubicada en el segmento basal lateral del lóbulo inferior derecho, sugerente de un infarto pulmonar. Nódulo pulmonar de 3mm en el segmento basal anterior del lóbulo inferior derecho de aspecto indeterminado. Nódulo pulmonar de 2mm en el segmento ápico posterior del lóbulo superior izquierdo y otros dos de 3mm en el segmento basal lateral del lóbulo inferior izquierdo, uno de ellos de localización subpleural. Todos de aspecto indeterminado.
Impresión diagnóstica: Tromboembolismo pulmonar agudo de ramas segmentarias basales del lóbulo inferior derecho asociado a opacidad sugerente de pequeño infarto pulmonar sin signos de sobrecarga del ventrículo derecho Probable trombo en una rama subsegmentaria basal medial del lóbulo inferior izquierdo.